TC DE TÓRAX
DESCRIPCIÓN DE HALLAZGOS: No se observan defectos de llene en el árbol arterial pulmonar compatibles con trombos. Tronco de la arteria pulmonar de 24 mm de diámetro. Cámaras cardiacas de tamaño conservado, con relación VD/VI < 1. Grandes vasos mediastínicos sin alteraciones. Placas calcificadas en la aorta abdominal. No se observan linfonodos mediastínicos aumentados de tamaño. Superficies pleurales y pericardio sin alteraciones. Tráquea-bronquios principales permeables. Opacidades en vidrio esmerilado y reticulares asociado a bronquiolectasias por tracción de distribución periférica sin claro gradiente ápico-basal, con respeto de los recesos costofrénicos posteriores. Nódulos pulmonares de hasta 4mm en el segmento medial del lóbulo medio (imagen 159), en el segmento superior del lóbulo inferior derecho (imagen 152), en el segmento basal posterior del lóbulo inferior derecho (imágenes 212 y 267), en la língula (imagen 174), en el segmento ápico posterior del lóbulo superior izquierdo (imágenes 130, 136). En este último segmento se observa un nódulo de 5mm (imagen 133). Esqueleto torácico sin lesiones traumáticas ni infiltrativas evidentes.
IMPRESIÓN DIAGNÓSTICA: Examen sin evidencias de tromboembolismo pulmonar. Enfermedad pulmonar difusa, con elementos de fibrosis, de patrón inconsistente con UIP. Nódulos pulmonares de naturaleza indeterminada. Ateromatosis aórtica.